HALLAZGOS: Se logra adecuado contraste a nivel de arteria pulmonar y ramas segmentarias. No se observan defectos de llene sugerentes de trombos. Arteria pulmonar a nivel de la bifurcación de calibre normal. Cámaras cardiacas de tamaño normal, sin desviación de septo y con relación VD/VI menor a 1. Árbol tráqueo-bronquial principal permeable. Grandes vasos mediastínicos de trayecto y calibre normal. Moderado derrame pleural izquierdo asociado a atelectasia pasiva del lobulo inferior ipsilateral. Atelectasia segmento basal medial y posterir del LID, asociado a derrame laminar ipsilateral. Leve enfisema centolobulillar No se observan nódulos pulmonares. No se observa linfonodos mediastínicos aumentados de tamaño.
IMPRESIÓN DIAGNÓSTICA: Examen negativo para tromboembolismo pulmonar.